TC de tórax
Hallazgos: Se logra adecuado contraste a nivel de arteria pulmonar y ramas segmentarias.No se observan defectos de llene sugerentes de trombos. Arteria pulmonar a nivel de la bifurcación de calibre normal. Corazón aumentado de tamaño, sin desviación del septo interventricular y con relación VD/VI menor a 1. Grandes vasos mediastínicos de trayecto y calibre normal. Tráquea y bronquios principales permeables. Tubo traqueal con extremo distal a nivel del bronquio fuente derecho. Engrosamiento del intersticio axial y periférico asociado a opacidades peribroncovasculares bilaterales marginadas por vidrio esmerilado Condensación atelectásica de casi la totalidad de ambos lóbulos inferiores. No se observa derrame pleural. No se observa linfonodos mediastínicos aumentados de tamaño. Catéter venoso central yugular derecho con extremo en vena cava superior.
Impresión diagnóstica: Examen negativo para tromboembolismo pulmonar. Signos de edema pulmonar, considerar distress respiratorio. Condensación atelectásica bibasal. Leve cardiomegalia. Intubación monobronquial derecha.